Tomografía computada de tórax

Antecedentes clínicos: Tumor renal. TBC tratada 1975. Se cuenta con estudios previos del y de 27/11/2015 para comparar.

Impresión diagnóstica:
Árbol traqueo-bronquial principal permeable. Cambios de aspecto secuelar del pulmón izquierdo, caracterizado por disminución del volumen a expensas del LS, bandas parenquimatosas retráctiles en la región apical y un nódulo con pequeñas calcificaciones. Numerosos nódulos pulmonares sólidos bilaterales algunos de los cuales han aumentado discretamente de tamaño . A modo ejemplo en el segmento inferior de la língula antes medía 6 mm, ahora mide 8 mm (imagen 180). El nódulo de mayor tamaño en lóbulo superior derecho, antes medía 11 mm, mide 13 (imagen 95). Al comparar con estudio del 2015, estos presentan un aumento de tamaño categórico. Superficies pleurales y pericardio sin alteraciones. Corazón de tamaño normal. Calcificaciones de arterias coronarias. Calcificación de la válvula aórtica. Grandes vasos mediastínicos de trayecto y calibre conservado. Calcificaciones parietales del arco aórtico, aorta descendente y tronco braquiocefálico. Linfonodos mediastínicos de tamaño conservado. No se observan lesiones óseas traumáticas ni destructivas. Foco de enostosis del cuerpo esternal y en T9 y T12. Nódulo tiroideo derecho heterogéneo, con algunas calcificaciones en su interior de 20 mm. Impresión tomográfica: Numerosos nódulos pulmonares de tamaño de mayor tamaño respecto a estudio de 2015. Cambios secuelares en LSI. Calcificación de la válvula aórtica. Ateromatosis aortocoronaria. Nódulo tiroideo derecho.